Informe de TC de tórax

Descripción de hallazgos:
Vía aérea central permeable. Parénquima pulmonar poco insuflado, opacidad de relleno alveolar en lóbulo inferior izquierdo, patrón micronodular sin cambios respecto a tomografía previa. Derrame pleural organizado con múltiples lóculos de moderada cuantía a derecha, con signos de engrosamiento difuso de la pleura. A izquierda a hay moderado derrame, con un tubo de drenaje en su región media, y otro dirigido hacia el vértice, que no ha variado significativamente respecto a tomografía previa. Engrosamiento de las partes blandas de la pared torácica izquierda con enfisema, y en imagen de hematoma aplanado, que respecto a estudio previo presenta menor enfisema. Sonda enteral por esófago torácico con extremo a nivel gástrico. Vía venosa por acceso periférico en extremidad superior derecha con extremo distal en la vena cava superior. Derrame pericárdico laminar. Neumotórax izquierdo laminar. Resto sin cambios.